Informe de TC de tórax

Hallazgos:
Tráquea y bronquios permeables, de calibre normal. Parénquima pulmonar de estructura conservada sin focos de condensación. Nódulo de 3 mm en el segmento anterior del lóbulo superior derecho. Grandes vasos de configuración y calibre normal. Placas de ateroma calcificadas en las paredes aórticas Corazón de tamaño normal. Linfonodos mediastínicos sin alteraciones.

Impresión diagnóstica:
Pequeño nódulo pulmonar en el lóbulo superior derecho de naturaleza indeterminada.